TOMOGRAFÍA COMPUTADA DE TÓRAX
DESCRIPCIÓN DE HALLAZGOS: Insuflación pulmonar adecuada. No se observan nódulos pulmonares No se observa focos de condensación. El árbol traqueo bronquial principal se observa permeable, mide aproximadamente 8 cm de longitud en el eje cráneo caudal, sin signos sugerentes de invasión extraparietal. El esófago se observa dilatado hacia proximal. Cámaras cardíacas de tamaño normal. La lesión esofágica provoca una discreta impronta en la pared posterior de la aurícula izquierda. Linfonodos discretamente aumentados de tamaño en el ligamento gastrohepático.
IMPRESIÓN DIAGNÓSTICA: Tumor esofágico distal endoluminal.